Informe de TC de tórax

Antecedentes:
Obs neoplasia oculta, derrame pericárdico, accidente cerebrovascular isquémico parietal derecho.

Hallazgos:
Adquisición en espiración y con leve artefacto de movimiento respiratorio, lo que degrada la calidad de imagen. Vía aérea principal permeable. Pequeñas opacidades de relleno alveolar en la periferia del lóbulo inferior derecho. Opacidades en vidrio esmerilado bilaterales de predominio en lóbulos superiores, que pudieran ser hipoventilatorias. Leve engrosamiento septal liso. No se observa nódulos pulmonares sospechosos. Leve derrame pleural bilateral, algo mayor a izquierda. Grandes vasos mediastínicos de calibre conservado. Elongación de los troncos supraaórticos. Placas de ateroma calcificadas parietales aórticas Corazón aumentado de tamaño, especialmente a expensas de las aurículas. Moderado derrame pericárdico, con densidad de líquido. No se observa adenopatías mediastínicas. Algunos linfonodos axilares bilaterales de hasta 15 mm en el eje mayor. Nódulo de aproximadamente 12 mm en la región mamaria izquierda. Esqueleto torácico sin lesiones infiltrativas. Hipercifosis y severos cambios degenerativos en columna vertebral. Tiroides aumentada de tamaño, especialmente el lóbulo derecho, heterogénea, con nódulos.

Impresión:
Moderado derrame pericárdico y leve derrame pleural bilateral. Leves signos de congestión pulmonar. Cardiomegalia. Ateromatosis aórtica. Bocio nodular. Pequeñas adenopatías axilares bilaterales, inespecíficas. Nódulo mamario izquierdo.